Descripción de hallazgos:
Árbol traqueo bronquial principal permeable. En parénquima pulmonar persisten áreas de fibrosis caracterizadas por fina opacidades reticulares intralobulilares, disminución de volumen y bronquiectasias por tracción comprometiendo la periferia de los segmentos basales de ambos lóbulos inferiores, sin variación. En lóbulos superiores persisten áreas de atrapamiento aéreo sin variación significativa, se han agregado focos mal delimitados de aumento de la densidad del parénquima en vidrio esmerilado no evidente en estudio previo. Una lesión cavitada en segmento superior del lóbulo inferior izquierdo actualmente se ve representada por una banda parenquimatosa densa retráctil de aspecto cicatricial. No observo áreas de condensación parenquimatosa. No se observa derrame pleural. En el mediastino no se observa adenopatias. La aorta de calibre normal. La arteria pulmonar tiene un diámetro de 2.7 cm en el tronco. Corazón de tamaño normal, calcificaciones en anillo valvular mitral. Mínimo derrame pericárdico laminar anterior.

Impresión:
Focos de aumento de la densidad “vidrio esmerilado” no evidente en estudio previo, podrían representar progresión de su enfermedad intersticial o una infección por germen oportunista. Control de enfermedad pulmonar intersticial con elementos de fibrosis, los que no han variado significativamente respecto a estudio previo.